TC de tórax
Descripción de hallazgos: Vía aérea principal permeable. Cambios postquirúrgicos pulmonares derechos. Persiste el área peribronquial en vidrio esmerilado en el segmento posterior del lóbulo inferior izquierdo. Los nódulos pulmonares previamente conocidos han aumentado de tamaño. A modo ejemplo el mayor, ubicado en segmento posterior del lóbulo inferior izquierdo antes medía 14 mm y actualmente 20 mm (imagen 225). Los otros nódulos bilaterales más pequeños también muestran leve aumento de tamaño y algunos muestran cavitación (imagen 162 y 221). A modo de ejemplo el nódulo del segmento anterior del lóbulo inferior derecho que medía 4 mm, actualmente mide 8 mm (imagen 163). No se identifica derrame pleural. Corazón de tamaño normal. Grandes vasos mediastínicos de calibre normal. Ateromatosis aórtica. Variante anatómica de arteria subclavia derecha aberrante. No se observa linfonodos mediastínicos mayores a 10 mm de diámetro. Esqueleto torácico sin lesiones traumáticas ni agresivas. Reservorio de quimioterapia pectoral derecho, con extremo distal del catéter en la vena cava superior.
Impresión: Aumento de tamaño de los nódulos pulmonares bilaterales, con cavitación de algunos de ellos. Resto de estudio sin cambios significativos.